TC de tórax
Hallazgos: Árbol tráqueo-bronquial principal permeable. Dilatación de la aorta ascendente. . Se observa arteria subclavia derecha aberrante, como variante anatómica. No se observa linfonodos mediastínicos aumentados de tamaño. Pulmones bien insuflados, sin sombras de condensación ni nódulos. Quiste pulmonar de 13 mm en segmento anteromedial basal del lóbulo inferior izquierdo. No se observa derrame pleural. Corazón de tamaño normal. Derrame pericárdico laminar.
Impresión diagnóstica: Arteria subclavia derecha aberrante como variante anatómica. Quiste pulmonar lóbulo inferior izquierdo. Derrame pericardico laminar. Aneurisma de la aorta ascendente.